Tomografía computada de tórax
Hallazgos: Vía aérea principal permeable. Tubo traqueal en posición baja, a 10 mm de la carina. Secreciones traqueales. Prácticamente han desaparecido las extensas opacidades en vidrio esmerilado bilaterales descritas previamente, persistiendo un tenue vidrio esmerilado perihiliar. Pequeños focos de relleno alveolar periféricos en segmentos superior y basal anterior del lóbulo inferior derecho, sin cambios. Pequeña opacidad nodular lingular, inespecífica. Moderado enfisema pulmonar de predominio centrolobulillar. Leve derrame pleural bilateral. Grandes vasos mediastínicos permeables y calibre conservado. Calcificaciones parietales aórticas. Corazón de tamaño normal. No se observa derrame pericárdico. Calcificaciones coronarias. Linfonodos mediastínicos menores de 10 mm. Dos sondas enterales avanzadas a abdomen. Catéter central derecho con extremo distal en vena cava superior. No se observa lesiones óseas traumáticas ni destructivas. Tubo de drenaje subfrénico derecho. Pequeña imagen sugerente hipodensa con realce periférico de 13 mm en la periferia del lóbulo hepático derecho. Líquido libre peritoneal perihepático. Pequeña hernia de la pared abdominal de la línea media supraumbilical con contenido adiposo, por defecto parietal de 30 mm, sin signos de complicación.
Impresión: Resolución casi completa del vidrio esmerilado bilateral. Pequeños focos de relleno alveolar del lóbulo inferior derecho, sin cambios. Moderado enfisema pulmonar. Leve derrame pleural bilateral.